TC de tórax
Hallazgos: Árbol traqueo-bronquial principal permeable. Pulmones adecuadamente insuflados, sin imágenes de condensación. Nódulos pulmonares menores de 6 mm, sin cambios significativos respecto a estudio previo. No han aparecido nuevos nódulos. Superficies pleurales y pericardio sin alteraciones. Corazón de tamaño normal. Grandes vasos mediastínicos de trayecto y calibre normales. Ateromatosis calcifica de la aorta No se observan linfonodos mediastínicos aumentados de tamaño. Esqueleto torácico sin lesiones traumáticas ni infiltrativas evidentes. Resto del estudio sin nuevos hallazgos de relevancia para consignar.
Impresión diagnóstica: Nódulos pulmonares bilaterales, sin cambios respecto a estudio previo. Resto del estudio sin cambios.